Antecedentes: Obs tromboembolismo pulmonar versus complicación intraabdominal, operación de Hartman por tumor perforado hace 4 días. Taquicardia y disnea.
Descripción de hallazgos: Contraste subóptimo de la arteria pulmonar. En estas condiciones, no se observa trombos en sus ramas principales. Tronco de la arteria pulmonar de calibre normal. Cámaras cardíacas de tamaño normal. No se observa derrame pericárdico. Derrame pleural bilateral moderado a derecha y leve a izquierda. No se observa linfonodos mediastínicos mayores de 10 mm. Nódulos tiroideos izquierdos con algunas calcificaciones. Vía aérea principal permeable. Algunas impactaciones mucosas en la vía aérea distal de los lóbulos inferiores. Atelectasia parcial de los lóbulos inferiores. No se observa focos de condensación ni nódulos sospechosos. Algunas opacidades en vidrio esmerilado en el segmento apical del lóbulo superior derecho, de aspecto inflamatorio. Leve engrosamiento septal liso bilateral, mayor en lóbulos superiores. Esqueleto torácico sin lesiones destructivas. Aumento de densidad de las partes blandas de la pared torácica inferior derecha.
Impresión: Sin evidencias de tromboembolismo pulmonar, en las condiciones descritas. Derrame pleural bilateral. Algunos signos de congestión pulmonar. Nódulos tiroideos izquierdos.